TC de tórax

Hallazgos:
Vía aérea principal permeable. Estabilidad en el tamaño de los nódulos pulmonares bilaterales, algunos con aspecto de linfonodos intrapulmonares, el mayor de 5 mm en el segmento superior del lóbulo inferior derecho (imagen 188). No han aparecido nódulos sospechosos. Leve enfisema pulmonar paraseptal apical bilateral. Superficies pleurales sin alteraciones. Relación VD/VI mayor a 1. Pericardio sin alteraciones. Grandes vasos mediastínicos de calibre y trayecto conservados. No se identifican linfonodos mediastínicos mayores de 10 mm. No han aparecido lesiones ósea agresivas. Reservorio de quimioterapia en el tejido subcutáneo de la pared torácica derecha con extremo de catéter en vena cava superior. Dilatación del esófago cervical y torácico, con contenido líquido - aire, sin identificar engrosamientos parietales.

Impresión diagnóstica:
Estabilidad en el tamaño de los nódulos pulmonares bilaterales. Dilatación esofágica. Resto del examen sin cambios.